TC DE TÓRAX

HALLAZGOS:
Vía aérea principal permeable. No se observa focos de condensación. Muy tenues focos periféricos de vidrio esmerilado en los segmentos posterior del lóbulo superior derecho, apicoposterior de lóbulo superior izquierdo y en los lóbulos inferiores, significativamente menores que en estudio previo. No se observan nódulos de carácter sospechoso ni derrame pleural. Grandes vasos mediastínicos de calibre conservado. Corazón de tamaño normal, no se observa derrame pericárdico. Tampoco se identificaron adenopatías ni de lesiones óseas de carácter agresivo. Acuñamiento vertebral lumbar superior y quistes renales izquierdos, descritos en estudios anteriores.

IMPRESIÓN DIAGNÓSTICA:
Resolución casi completa del vidrio esmerilado multifocal bilateral. Resto del examen sin cambios significativos.